TC DE TÓRAX
DESCRIPCIÓN DE HALLAZGOS: Árbol tráqueo-bronquial principal permeable. Grandes vasos mediastínicos de trayecto y calibre normal. Pulmones bien insuflados, sin imágenes de condensación. Bandas atelectásicas subsegmentarias bilaterales. Nódulo ubicado en el segmento superior del LID, de 2 mm. Nódulo ubicado en el segmento basal-posterior del LID, de 2 mm. No se observa derrame pleural. Se observan algunos linfonodos perihiliares derechos calcificados. Corazón de tamaño normal. Coronaria derecha naciendo del seno de valsalva izquierdo. Catéter venoso central insinuado en vena cava superior. Lóbulo tiroídeo derecho aumentado de tamaño, con algunas imágenes hipodensas y calcificaciones en su interior.
IMPRESIÓN: Pequeños nódulos pulmonares de naturaleza indeterminada, sin cambios. Aumento de volumen tiroideo derecho.